TOMOGRAFÍA COMPUTADA DE TÓRAX

DESCRIPCIÓN DE HALLAZGOS:
Se logra adecuada opacificación de arteria pulmonar y sus ramas segmentarias. No se observan defectos de llene sugerentes de trombos. Arteria pulmonar a nivel de la bifurcación mide 30 mm. Cámaras cardiacas aumentadas de tamaño, con relación VD/VI menor a 1. Calcificaciones de los planos valvulares y arterias coronarias. Leve derrame pericardico. Grandes vasos mediastínicos de calibre normal, con múltiples placas de ateroma calcificadas. Catéter de hemodiálisis yugular derecho con extremo distal insinuado en aurícula ipsilateral. No se observa linfonodos mediastínicos aumentados de tamaño. Árbol tráqueo-bronquial principal permeable. Pulmones regularmente insuflados, sin imágenes de condensación. No se observa derrame pleural. Importantes cambios degenerativos asociados a acentuación de la cifosis dorsal.

IMPRESIÓN DIAGNÓSTICA:
Examen sin evidencias de tromboembolismo pulmonar. Ateromatosis calcica de la aorta torácica y sus ramas principales. Cardiomegalia con leve derrame pericardico.